INFORME DE TC DE TÓRAX

HALLAZGOS:
Tráquea y bronquios principales permeables. Enfisema paraseptal en ambos lóbulos superiores, mayor a derecha y escasas áreas de enfisema centrolobulillar en los lóbulos inferiores. Nodulo de 8 mm en el segmento basal lateral del lobulo inferior derecho. Superficies pleurales lisas. No se observa neumotórax ni derrame pleural. Grandes vasos mediastínicos de trayecto normal, con placas de ateromas calcificadas en aorta y arterias coronarias. Camaras cardíacas de tamaño en rangos normales. No se identifica linfonodos aumentados de tamaño en el mediastino. Imágenes nodulares calcificadas de hasta 5 mm en el hígado.

IMPRESIÓN:
Enfisema pulmonar. Nodulo de naturaleza indeterminada en el lobulo inferior derecho. Ateromatosis cálcica de aorta y arterias coronarias.